Informe de TC de tórax

Hallazgos:
Árbol traqueo-bronquial principal permeable. Condensación del LII asociada a extenso derrame pleural ipsilateral, con un espesor de hasta 4,6 cm y loculos hacia anterior y medial. Determina atelectasia del LII. Pequeños focos de condensación en el segmento anterior del LSD, lóbulo medio y segmento basal anterior del LID. Se observan nódulos irregulares de 12 y 11 mm en los segmentos superior y basal lateral del LID respectivamente, y otros periféricos en segmento medial del LM y anterior del LSD. No se observa derrame pleural a derecha. Corazón de tamaño normal. Grandes vasos mediastínicos de trayecto y calibre normales. Adenopatías subcarinales de hasta 15 mm Esqueleto torácico sin lesiones. Engrosamiento nodular de suprarrenal izquierda.

Impresión:
Condensación del LII asociada a extenso derrame pleural ipsilateral, con áreas encapsuladas. Se sugiere estudiar con TC contrastada. Imágenes nodulares pulmonares derechas, pueden corresponder a focos inflamatorios, se sugiere controlar precozmente con TAC. Nódulo inespecífico glándula suprarrenal izquierda.